Tomografía computada de tórax
Descripción de hallazgos: Adecuado contraste de la arteria pulmonar y sus ramas, no se observaron defectos de llenado que sugieran trombos. El tronco de la arteria pulmonar de calibre conservado, mide 26 mm. Corazón de tamaño normal, no se observa derrame pericárdico. Aorta torácica permeable y de calibre normal. No se observaron adenopatías. No se identifica derrame pleural ni neumotórax. Sonda enteral avanzada a estómago. Vía aérea principal permeable. El compromiso pulmonar respecto a tomografía del 18 de mayo ha disminuido significativamente, si bien aún afecta todos los lóbulos, ahora corresponden a pequeños focos de condensación y vidrio esmerilado predominantemente peribroncovasculares, algunas confluentes en la periferia y en los lóbulos superiores. Sin lesiones óseas de carácter agresivo. Disminución difusa de la densidad hepática, compatible con esteatosis.
Impresión diagnóstica: Sin evidencias de tromboembolismo pulmonar. Disminución del compromiso alveolar bilateral.